Informe de TC de tórax
Hallazgos: Aorta torácica con severos cambios ateromatosos, consistentes en placas parcialmente calcificadas, alguna en superficie irregular, y tortuosidad del segmento descendente. Corazón de tamaño normal. No observo derrame pericárdico. Calcificaciones coronarias. Voluminosa hernia hiatal por deslizamiento. No observo adenopatías mediastínicas, hiliares, ni supraclaviculares. Como variante hay un pequeño divertículo de dictus arterioso, sin observar permeabilidad de este. Tráquea y bronquios principales permeables. Pulmones poco insuflados, con bronquiectasia aislada en lóbulo superior derecho como opacidades hipoventilatorias basal posterior bilateral y escasos fenómenos de fibrosis cortical en los senos costofrénicos. Fractura flexo-compresiva con acuñamiento anterior del cuerpo vertebral T11.
Impresión: Ateromatosis de la aorta torácica. Hernia hiatal. Bronquiectasias del lóbulo superior derecho. No observo evidencias de lesión neoplásica intratorácica. Fractura de aspecto osteoporótica de cuerpo vertebral dorsal bajo.